TC de tórax
Hallazgos: Tubo de traqueostomía bien posicionado. Pared traqueal de morfología y grosor conservado, sin imágenes de solución de continuidad. No se observan colecciones peritraqueales. Esófago de morfología y tamaño conservado. Bronquios permeables y de calibre normal. Derrame pleural derecho moderado. Atelectasia en el lóbulo inferior y parte del segmento posterior del lóbulo superior, asociado al derrame. Derrame pleural marginal izquierdo y atelectasia subpleural basal posterior. Grandes vasos mediastínicos de trayecto y calibre conservado. Vías venosas con extremo en vena cava superior. Moderado derrame pericárdico con densidad en rango líquido. No se observan colecciones en el mediastino.
Impresión: Examen sin hallazgos sospechosos de una fístula entero-torácica. Derrame pleural derecho moderado y laminar izquierdo. Atelectasia en ambos lóbulos inferiores asociado al derrame. Moderado derrame pericárdico.